TC DE TÓRAX

DESCRIPCIÓN DE HALLAZGOS:
Los nódulos pulmonares descritos en examen previo no presentan cambios de morfología ni tamaño. No han aparecido otros nódulos. Banda cicatricial en el lóbulo superior izquierdo, asociado a dilatación bronquial. Quiste pulmonar en el lóbulo superior izquierdo de 11 mm, sin variación. Superficies pleurales normales. Grandes vasos de configuración y calibre conservado. Placas de ateromas calcificadas en aorta y arterias coronaria. Corazón de tamaño normal. Linfonodos mediastínicos normales. Tiroides de estructura heterogénea con imágenes nodulares en su espesor

IMPRESIÓN:
Nódulos pulmonares estables al comparar con estudio anterior. Banda cicatricial y bronquiectasia en el lóbulo superior izquierdo. Arteriosclerosis aortica y de arterias coronarias.